Informe de TC de tórax
Hallazgos: Árbol tráqueo bronquial principal permeable. No se identifica focos de condensación. No se observa nódulos mayores a 4 mm. No se identifica derrame pleural. Corazón de tamaño normal. Pericardio sin alteraciones. Calcificaciones en relación a la válvula aórtica. Grandes vasos mediastínicos de trayecto y calibre conservado. Placas de ateroma calcificadas en cayado aórtico, aorta descendente y coronaria izquierda. No se observan linfonodos mediastínicos mayores a 10 mm. No se observa lesiones óseas traumáticas ni destructivas. Signos de esófago - entero anastomosis.
Impresión: Examen sin evidencias de diseminación intratorácica de primario conocido. Ateromatosis aórtica y coronaria.